Informe de TC de tórax

Hallazgos:
Tráquea y bronquios principales permeables. Engrosamiento difuso de las paredes bronquiales. No se observa imágenes de condensación. Pequeños nódulos calcificados bilaterales benignos. No se observa nódulos sospechosos. Enfermedad intersticial pulmonar difusa con predominio periférico-basal, caracterizada por panalización extensa, bronquiectasias por tracción y enfisema paraseptal. El vidrio esmerilado parcheado de predominio en los lóbulos superiores visible en tomografía previa ha disminuido significativamente. Catéter con su extremo distal insinuado en aurícula derecha. Derrame pleural laminar bilateral. Corazón con aumento de tamaño de las cámaras derechas. Calcificaciones coronarias. Calcificaciones en las paredes aorticas. Arteria pulmonar aumentada de tamaño (36 mm). Adenopatías mediastínicas e hiliares bilaterales, relativamente estables. Fractura con signos de consolidación en evolución del 2do arco anterior costal derecho. Otras pequeñas secuelas de fracturas costales anteriores derechas. Pequeños nódulos tiroideos hipodensos.

Impresión:
Hallazgos compatibles con fibrosis pulmonar, con patrón de UIP, estable. Significativa disminución del vidrio esmerilado bilateral. Derrame pleural laminar bilateral. Signos de hipertensión pulmonar. Adenopatías mediastínicas. Ateromatosis aortocoronaria.